Tomografía computada de tórax

Hallazgos:
Tráquea y bronquios principales permeables. No se observan imágenes de condensación ni nódulos sospechosos. Bandas atelectásicas bibasales y en língula. Grandes vasos mediastínicos de calibre y trayecto conservados. Pequeñas placas ateromatosas en aorta descendente y en origen de la arteria subclavia izquierda. Superficies pleurales y pericardio sin alteraciones. Corazón de tamaño normal. No se observan adenopatías mediastínicas ni axilares. Esqueleto torácico sin lesiones de aspecto infiltrativo evidentes. En segmentos visibles del abdomen se observan al menos dos lesiones focales hepáticas en segmentos VI y VII y algunas adenopatías en hilio hepático, acordes con diagnóstico de referencia. Esplenomegalia de 13 cm. Pequeña calcificación vesicular, que pudiera corresponder a microlitiasis.

Impresión diagnóstica:
Examen sin evidencia de diseminación torácica de primario conocido. Mínima ateromatosis aórtica y de vasos supraaórticos.